TC de tórax

Hallazgos:
Árbol tráqueo-bronquial principal permeable. Pulmones bien insuflados, sin imágenes de condensación. Nódulo de 3 mm en el segmento anterior del LSD, sin cambios. Nódulo subpleural de 6 mm en el segmento superior del LID, sin cambios. Nódulo periférico de 5 mm en el segmento basal posterior del LID, sin cambios. No se observa derrame pleural. Grandes vasos mediastínicos de trayecto y calibre normal. Raíz de arteria pulmonar mide 23 mm. Corazón de tamaño normal No se observa linfonodos mediastínicos aumentados de tamaño. Reservorio de catéter de quimioterapia en región pectoral izquierda y su extremo distal en vena cava superior.

Impresión:
Nódulos pulmonares estables.